TC de tórax
Hallazgos: Árbol tráqueo-bronquial principal permeable. Bronquiectasias cilíndricas y varicosas en segmento anterior y lingular del lóbulo superior izquierdo, con disminución de volumen en los segmentos lingular superior e inferior, de aspecto cicatricial. En el segmento medial del lóbulo medio también se identifica pequeñas bronquioloectasias asociadas a fenómenos atelectásicos. Bronquiectasias y bronquiolectasias cilíndricas en el lóbulo superior derecho, con ocupación bronquial distal en el segmento posterior. No se observa imágenes de condensación. Nódulo subpleural de 7 mm en el segmento lateral del lóbulo medio (imagen 203, serie 1). Nódulo de 5 mm adyacente a la cisura menor (imagen 156, serie 1). Nódulo en vidrio esmerilado en el segmento superior del lóbulo inferior izquierdo (imagen 150). Nódulo de 3 mm en segmento basal anterior del lóbulo inferior derecho (imagen 219). Imagen hipodensa alargada adyacente al bronquio lingular, posiblemente broncocele, de 27 mm. Superficies pleurales y pericardio sin alteraciones. Corazón de tamaño normal. Grandes vasos mediastínicos de trayecto y calibre conservado. Placas de ateroma hipodensas parietales aórticas. Pequeña malformación vascular pulmonar de 10 mm en el lóbulo superior izquierdo, dependiente de una pequeña rama de la arteria pulmonar y con drenaje a la vena pulmonar superior. No se observa linfonodos mediastínicos aumentados de tamaño. Linfonodos calcificados subcarinales. No se observa lesiones óseas destructivas. Pectus excavatum.
Impresión diagnóstica: Bronquiectasias, bronquioloectasias y fenómenos atelectásicos en lóbulos superiores y lóbulo medio. Nódulos pulmonares bilaterales de naturaleza indeterminada. Pequeña MAV del lóbulo superior izquierdo. Pectus excavatum. Ateromatosis aórtica.